Tomografía computada de tórax
Hallazgos: Árbol traqueobronquial principal permeable. Parénquima pulmonar sin focos. Nódulo de 4 mm en el lóbulo inferior derecho (imagen 153). Dos nódulos de 3 y 4 mm en el lóbulo inferior izquierdo (imagen 204 y 218 respectivamente). Estos nódulos estaban presentes en una tomografía del año 2012. Superficies pleurales lisas. No hay evidencias de derrame pleural. Corazón de tamaño normal. Grandes vasos del mediastino de calibre normal, permeables. Escasas placas aórticas calcificadas. Linfonodos mediastínicos de tamaño normal. Esqueleto torácico sin lesiones traumáticas ni destructivas.
Impresión: Pequeños nódulos pulmonares benignos. Ateromatosis aórtica.